TC de tórax

Descripción de hallazgos:
Tráquea y bronquios de calibre normal, permeables. Granuloma calcificado 8 mm en segmento apical del lóbulo superior derecho. No se identifican otras lesiones nodulares pulmonares ni áreas de condensación. Banda atelectásica subsegmentaria en lóbulo inferior derecho. No se identifican derrame pleural. Calcificaciones en arterias coronarias. Arteria pulmonar de calibre normal. Aorta de calibre y trayecto normales, con algunas placas de ateroma en las paredes. Tronco vasculares supraaórticos permeables. No se identifica adenopatías en mediastino. Pequeña hernia de hiato por deslizamiento. Secuela de fracturas costales izquierdas consolidadas en arcos anteriores. No se identifican lesiones destructivas.

Impresión diagnóstica:
Examen sin evidencias de diseminación al tórax. Ateromatosis aortocoronaria.